Informe de TC de tórax
Hallazgos: Árbol traqueobronquial principal permeable. Densidad en vidrio esmerilado, asociado a leve engrosamiento de septos interlobulillares en región subpleural posterior de lóbulo inferior derecho, inespecífica. No se observan nódulos ni focos de condensación. Grandes vasos mediastínicos de calibre normal. La arteria pulmonar mide 21 mm, la aorta ascendente 31 mm y la descendente 22 mm. Calcificaciones parietales aórticas. No se observan linfonodos mediastínicos, hiliares ni parietales aumentados de tamaño. Pleura y pericardio sin alteraciones. Corazón de tamaño normal. Estructura ósea dorsal con mineralización disminuida y múltiples imágenes osteolíticas, de bordes escleróticas, algunas con compromiso de la cortical.
Impresión diagnóstica: Lesiones óseas líticas que pueden ser secundarias a mieloma múltiple o implantes secundarios.